Informe de TC de tórax
Descripción de hallazgos: Árbol tráqueo-bronquial principal permeable. Secreciones en traquea y bronquios. No se observan imágenes de condensación ni nódulos. Tenues opacidades nodulares centrolobulillares en vidrio esmerilado en lóbulos superiores. Bronquiectasia aislada en el LSD. Disminución de volumen y leve aumento de densidad en el lóbulo medio con ocupación del bronquio para este lóbulo que revierte luego de las maniobras de tos. No se observa derrame pleural. Grandes vasos mediastínicos de trayecto y calibre normal. No se observa linfonodos mediastínicos aumentados de tamaño. Corazón de tamaño normal. Nódulo tiroideo derecho de 13 X 9mm.
Impresión: Tenues signos de bronquiolitis respiratoria. Bronquiectasia aislada en el LSD.